Informe de TC de tórax

Hallazgos:
Vía aérea principal permeable. No se identifica imágenes de condensación. Nódulos pulmonares sólidos bilaterales de morfología triangular, menores de 3 mm, con aspecto de linfonodos intrapulmonares. No se reconoce nódulos sospechosos. No se observa derrame pleural. Corazón de tamaño normal. No se reconoce derrame pericárdico. Grandes vasos mediastínicos de calibre y trayecto conservados. Ateromatosis calcificada en el arco aórtico. No se observa adenopatías mediastínicas. Esqueleto sin lesiones traumáticas ni destructivas evidentes. Pequeña hernia hiatal.

Impresión diagnóstica:
TC de tórax sin evidencia lesión traumática. Ateromatosis calcificada aórtica.